Informe de TC de tórax
Hallazgos: Árbol tráqueobronquial principal permeable. Pulmones regularmente insuflados. En este estudio los diminutos nódulos descritos anteriormente no han variado. Nuevo nódulo sólido de márgenes irregulares de 5 mm en LSD (Imagen 32). Opacidades reticulares periféricas en los segmentos declives de los lóbulos inferiores, por hipoventilación. Leve derrame pleural bilateral, de predominio izquierdo. Corazón de tamaño normal. Pericardio sin alteraciones. Grandes vasos mediastínicos de trayecto y calibre conservado. Linfonodos mediastínicos levemente aumentados de tamaño, sin cambios. Adenopatías axilares bilaterales de menor tamaño respecto a estudio previo. Vía venosa central yugular derecha con extremo distal en vena cava superior. Esqueleto torácico sin alteraciones.
Impresión: Nódulo pulmonar del LSD de reciente aparición, en el contexto probablemente de naturaleza inflamatoria-infecciosa. Diminutos nódulos pulmonares indeterminados estables. Leve derrame pleural bilateral, mayor a izquierda. Regresión de adenopatías axilares.